TOMOGRAFÍA COMPUTADA DE TÓRAX

HALLAZGOS:
Árbol traqueo-bronquial principal permeable. No se observan imágenes de condensación ni nódulos de carácter sospechoso. Algunos granulomas calcificados, el de mayor tamaño en el segmento apical del lóbulo superior derecho. Bandas atelectásicas subsegmentarias en ambas bases, lóbulo medio y língula. Atelectasia pasiva basal izquierda. Leve derrame pleural izquierdo, con contenido denso hacia el aspecto más declive de hasta 60UH. No se observa neumotórax ni derrame pericárdico. Corazón de tamaño normal. Grandes vasos mediastínicos de trayecto y calibre normales. Placas de ateroma calcificadas en la aorta, origen de los vasos supraaórticos y en las arterias coronarias. No se observan linfonodos mediastínicos aumentados de tamaño. Algunas adenopatías calcificadas mediastínicas e hiliares a derecha. Fractura de los arcos costales izquierdos en su aspecto posterior, desde la 7° a la 10ª costilla. No se identifican otras lesiones traumáticas ni infiltrativas. Aumento de volumen y densidad de las partes blandas de la pared torácica postero-lateral izquierda. Calcificaciones mamarias a izquierda. Quistes renales bilaterales.

IMPRESIÓN DIAGNÓSTICA:
Fractura de los arcos costales izquierdos en su aspecto posterior, desde la 7° a la 10ª costillas asociado a leve hemotórax izquierdo y atelectasia basal izquierda. Ateromatosis aorto-coronaria.